TC de tórax

Hallazgos:
Se cuenta con examen previo de junio 2010 para comparar. Tráquea y bronquios fuentes de calibre conservado, permeables. Pequeño divertículo traqueal dependiente de la pared posterolateral derecho, que mide 6 mm de diámetro transverso máximo No se identifican linfonodos mediastínicos, hiliares ni axilares mayores de 10 mm. Corazón de tamaño normal. Grandes vasos de trayecto y calibre normal. Pequeñas placas ateromatosas calcificadas aórticas. Volúmenes pulmonares conservados, persistiendo el tenue patrón en mosaico de predominio hacia las bases pulmonares. En el lóbulo inferior derecho se observa un quiste de 1.5 cm. y en el lóbulo inferior izquierdo dos quistes de 1.3 y 0.7 cm, sin variaciones. No hay cambios en el número y tamaño de las pequeños nódulos pulmonares bilaterales, de naturaleza indeterminada no mayores de 3 mm.